TC de tórax

Descripción de hallazgos:
Árbol tráqueo-bronquial principal permeable. Discreto engrosamiento de las paredes bronquiales. Arquitectura pulmonar conservada. Patrón de mosaico pulmonar bilateral, que se acentúa en fases espirativas, compatible con atrapamiento aéreo. No se aprecian focos de condensación ni nódulos mayores de 4 mm. Superficies pleurales y pericardio sin alteraciones. No se aprecia derrame pleural. Corazón de tamaño normal. Grandes vasos mediastínicos y supra-aórticos de calibre y trayecto normales. Linfonodos mediastínicos de tamaño conservado, con algunos infracarinales calcificados. Esqueleto torácico sin lesiones traumáticas ni infiltrativas evidentes. Disminución difusa de la densidad hepática.

Impresión diagnóstica:
Signos de enfermedad de la vía aérea pequeña (bronquiolitis constrictiva). Esteatosis hepática difusa.